Hallazgos: Tráquea y bronquios principales de calibre normal, permeables. No se identifican focos de condensación ni nódulos mayores de 4 mm. Banda atelectásica subsegmentaria segmentos posterior ambos lóbulos inferiores. Escasas imágenes de enfisema. Superficies pleurales normales. Corazón de tamaño y configuración normales. Arteria pulmonar de calibre normal. Aorta calibre y trayecto normal, con placa ateroma calcificada la pared. Tronco vasculares supraaórticos de calibre normal. No se identifican adenopatías mediastino ni axilas. Esófago sin lesiones. Pared torácica cava sin lesiones. No se identifican lesiones óseas destructivas. Foco enostósico en cuerpo vertebral dorsal. Leves cambios cambios degenerativos.
Impresión: Discreto enfisema pulmonar . Ateromatosis aórtica.